INFORME DE TC DE TÓRAX
HALLAZGOS: Árbol traqueo-bronquial principal permeable. No se observa imágenes de condensación. No se observan nódulos sospechosos. Nódulo cisural izquierdo de 6 mm (imagen 130) y adosado a pleura de 5 mm en el segmento superior del lóbulo superior derecho (imagen 49), sin cambios. Superficies pleurales y pericardio sin alteraciones. Corazón de tamaño normal. Grandes vasos mediastínicos de trayecto y calibre normales, permeables. No se observan linfonodos mediastínicos aumentados de tamaño. Esqueleto torácico sin lesiones traumáticas ni infiltrativas evidentes. Extremo distal de reservorio de quimioterapia en aurícula derecha.
IMPRESIÓN: Examen sin evidencia de diseminación torácica de primario conocido.